Tomografía computada de tórax

Hallazgos:
Aorta torácica de calibre y trayecto conservados en todos sus segmentos. Pequeñas placas ateromatosas hipodensas. Tronco de la arteria pulmonar de 33 mm de diámetro. Corazón aumentado de tamaño, principalmente a expensas del ventrículo izquierdo. Linfonodos mediastínicos de tamaño normal. Superficies pleurales y pericardio sin alteraciones. Árbol traqueo-bronquial principal permeable. Pulmones adecuadamente insuflados, sin imágenes de condensación ni nódulos. Esqueleto torácico sin lesiones.

Impresión:
Dilatación del tronco de la arteria pulmonar. Cardiomegalia.